TC DE TÓRAX

ANTECEDENTES:
Cardiopatía coronaria. Examen preoperatorio.

HALLAZGOS:
Vía aérea permeable de calibre conservado. Leve engrosamiento bronquial. Leve enfisema paraseptal apical. No se observan focos de condensación o nódulos mayores de 5 mm. Leve vidrio esmerilado basal posterior izquierdo inespecífico. No se observa derrame pleural. Aorta de trayecto y calibre conservado. Placas de ateroma en la pared aórtica y arterias coronarias. En la aorta ascendente se observan algunas placas de calcio en la unión sino tubular y en la región superior hacia posterior. Arteria pulmonar de calibre conservado. Cambios post-revascularización miocárdica. Dos puentes aorto-coronarias (CD y circunfleja) y LIMA a la DA. Corazón con prominencia del VI. La mínima la distancia desde el VD a la región media del esternón es de 7 mm. Linfonodos hiliares y mediastínicos de tamaño normal. Esófago de grosor conservado. Suturas metálicas esternales.

IMPRESIÓN:
Aterosclerosis aórtica y coronaria. Revascularización miocárdica previa.